Tomografía computada de tórax
Hallazgos: Árbol traqueo-bronquial principal permeable. No se identifica focos de condensación ni nódulos pulmonares sospechosos. No se identifica derrame pleural ni pericárdico. No se identifica adenopatías mediastínicas. Corazón de tamaño normal. Gruesas calcificaciones en el plano valvular aórtico. Dilatación de la aorta ascendente, que mide 50 x 52 mm. La aorta torácica presenta algunas placas de ateroma predominantemente hipodensas parietales. Resto de los grandes vasos mediastínicos de calibre y trayecto habitual. No se observa lesiones óseas traumáticas ni destructivas. Imagen esclerótica en el noveno arco costal posterior izquierdo, compatible con foco de enostosis. Pequeñas imágenes hipodensas hepáticas de 37 mm, de aspecto quístico.
Impresión: Aneurisma de la aorta ascendente. Signos de valvulopatía aórtica.